TC DE TÓRAX
DESCRIPCIÓN DE HALLAZGOS: Traquea y bronquios principales permeables y de calibre normal. Tubo traqueal bien situado. Al comparar con estudio previo han disminuido significativamente las opacidades de relleno alveolar y en vidrio esmerilado visible, con persistencia de condensación en los segmentos basales del lóbulo inferior izquierdo. Hacia anterior se visualizan opacidades lineales, bronquiectasias y bronquiolectasias por tracción, que son compatibles con la evolución del distress respiratorio en fase cicatricial. Tubo de drenaje pleural en hemitórax derecho con extremo cercano al ápice. Condensación rodeando al tubo de drenaje siguiendo su trayecto en su porción inferior. No se observa derrame pleural. Grandes vasos de configuración y calibre conservado. Corazón de tamaño normal. Vía venosa con extremo insinuado en aurícula derecha. No se observa linfonodos hiliares o mediastínicos mayores de 10 mm.
IMPRESIÓN: Disminución significativa del compromiso parenquimatoso visualizado en Tomografía previa. Se ha agregado sólo una condensación alrededor del tubo de drenaje pleural derecho.